Antecedentes clínicos: Condensación del lóbulo inferior izquierdo, derrame pleural drenado. Obs complicación intraabdominal. Síndrome febril.
Hallazgos: Tráquea y bronquios permeables. Catéter de drenaje pleural izquierdo. Se ha resuelto derrame pleural. Persiste atelectasia y condensación del lóbulo inferior izquierdo, similar al estudio anterior. Ha aumentado levemente el derrame pleural derecho, con componente intracisural. No han aparecido focos de condensación. Aorta torácica y arteria pulmonar de calibre conservado. Placas de ateroma en la pared aórtica y arterias coronarias. Corazón de tamaño normal. No se observan adenopatías hiliares o mediastínicas. Estructura ósea sin lesiones. Edema de pared torácica.
Impresión: Resolución del derrame pleural izquierdo. Atelectasia y condensación del lóbulo inferior izquierdo. Derrame pleural derecho de leve mayor cuantía que en estudio previo.